INFORME DE TC DE TÓRAX

DESCRIPCIÓN DE HALLAZGOS:
Tráquea y bronquios principales permeables. Escasas imágenes de enfisema centrolobulillar. Focos aislados de atenuación en vidrio esmerilado en el lóbulo superior derecho. Finas bandas atelectásicas en língula y lóbulo medio. Engrosamiento septal liso en ambos lóbulos inferiores, más evidentes a derecha. Derrame pleural laminar a izquierda. Aumento de tamaño bi auricular. No se observa derrame pericárdico. Discreto aumento de tamaño de linfonodos mediastínicos.

IMPRESIÓN:
Con trol Ca prostata. Trazas de enfisema pulmonar. Focos de atenuación en vidrio esmerilado posiblemente de origen inflamatorio. Engrosamiento septal, posiblemente por edema cardiogenico. Derrame pleural laminar.